TC de tórax

Descripción de hallazgos:
Arbol traqueobronquial permeable. Sin imágenes de condensación. Se observa pequeño nódulo de 4 mm en segmento posterior del lóbulo inferior derecho sin cambios al comparar con examen anterior. Grandes vasos mediastínicos de trayecto y calibre normal. Corazón de tamaño normal. Superficie pleural y pericárdica sin alteraciones. No se observa derrame pleural. No se observa linfonodos mediastínicos aumentados de tamaño. Esqueleto torácico sin lesiones. Hígado con lesiones hipodensas sin cambios con respecto a examen previo.

Impresión diagnóstica:
Nódulo pulmonar derecho estable.